Descripción de hallazgos: En ambos lóbulos inferiores y predominantemente en los segmentos basales se observa focos de condensación lobulillar asociado a algunas áreas de atenuación en “vidrio esmerilado”. En el lóbulo superior izquierdo se observa también imágenes de similares características, distribuidas preferentemente en el segmento apico posterior. Formación quística, de pared fina, de 2.7 cm de diámetro en el segmento anterior del lobulo superior izquierdo. El árbol traqueobronquial principal se observa permeable. En mediastino medio se observa algunos linfonodos discretamente aumentados de tamaño en situación aortopulmonar y paratraqueales inferiores izquierdos. No se observa bronquiectasias. No se observa derrame pleural.
Impresión diagnóstica: Las imágenes descritas son compatibles con focos neumónicos ¿aspiración?